Hallazgos: Árbol traqueo-bronquial principal permeable. Foco de condensación que compromete los segmentos superior, basal posterior, basal lateral y basal anterior del LID. No se observan nódulos sospechosos. Leve enfisema centrolobulillar, más evidente hacia el LII. Superficies pleurales y pericardio sin alteraciones. Corazón de tamaño normal. Grandes vasos mediastínicos de trayecto y calibre normales. Placas calcificadas marginales en arco aórtico. Adenopatías hiliares derechas. No se observan linfonodos mediastínicos aumentados de tamaño. Esqueleto torácico sin lesiones traumáticas ni infiltrativas evidentes.
Impresión: Foco de condensación en el lóbulo inferior derecho. Leve enfisema pulmonar. Adenopatías hiliares derechas, posiblemente reactivas.